Informe de TC de tórax

Hallazgos:
Tráquea y bronquios principales permeables. No se observa focos de consolidación pulmonar. No se observa nódulos pulmonares mayores de 4 mm. Pequeños nódulos calcificados derechos, benignos. Leve enfisema paraseptal de predominio en el lóbulo superior derecho. Superficie pleural y pericárdica sin alteraciones. Grandes vasos mediastínicos de grosor y calibre normales. Corazón de tamaño normal. No se observa linfonodos mediastínicos aumentados de tamaño. No se observa lesiones traumáticas ni infiltrativas en esqueleto torácico. En cortes de abdomen superior visibles, se observa masa renal derecha sólido - quística, concordante con diagnóstico de referencia.

Impresión:
Leve enfisema pulmonar.